TOMOGRAFÍA COMPUTADA DE TÓRAX
HALLAZGOS: Artefacto por movimiento respiratorio. Buena opacificación de la arteria pulmonar y sus ramas. No se observa defectos de llene en el árbol arterial pulmonar compatibles con trombos. Tronco de la arteria pulmonar de 27 mm de diámetro. Resto de grandes vasos mediastínicos de calibre y trayecto normales, permeables. Cámaras cardíacas de tamaño conservado, con relación VD / VI < 1. Tubo de traqueostomía con extremo distal a 24 mm de la carina. Bronquios principales permeables. Extensas opacidades difusas bilaterales en vidrio esmerilado, de mayor cuantía respecto a estudio previo. Han aparecido focos de condensación en segmento superior de ambos lóbulos inferiores. Neumomediastino y enfisema de partes blandas de la pared torácica derecha y cervical de similar cuantía respecto a estudio previo. Neumotórax derecho escaso. Tubo pleural derecho con extremo distal en la cisura menor. No se observa derrame pleural. Pericardio sin alteraciones. Esófago con sonda enteral avanzada hacia el abdomen.
IMPRESIÓN: Estudio sin evidencias de tromboembolismo pulmonar. Extensas opacidades en vidrio esmerilado bilaterales, de mayor cuantía respecto a estudio previo y aparición de algunos focos de condensación. Escaso neumotórax derecho. Resto sin variaciones significativas.